Tomografía computada de tórax
Descripción de hallazgos: Árbol tráqueo-bronquial principal permeable. Grandes vasos mediastínicos de trayecto y calibre normal. Calcificación del cayado aórtico. Pulmones bien insuflados, bandas atelectásicas y aumento de grosor del intersticio axial peribroncovascular en el lóbulo inferior izquierdo. Nódulos pulmonares bilaterales, que miden hasta 7 mm. Signos de pleurodesis izquierda asociada a loculación de ocupa los dos tercios inferiores del espacio pleural, con contenido de densidad líquida. Linfonodos mediastínicos aumentados de tamaño, prevasculares, paratraqueales bilaterales, aortopulmonares y subcarinales. Corazón de tamaño normal. Enfisema subcutáneo izquierdo.
Impresión: Bandas atelectásicas y condensaciones pulmonares en el lóbulo inferior izquierdo. Aumento de grosor del intersticio axial en el lóbulo inferior izquierdo. Nódulos pulmonares bilaterales. Adenopatias mediastínicas. Pleurodesis izquierda con pequeños loculos en los dos tercios inferiores posteriores del espacio pleural